TC de tórax

Hallazgos:
Vía aérea principal permeable. No se observa focos de condensación. Finas bandas atelectásicas bibasales. No se observa derrame pleural. Grandes vasos mediastínicos permeables, numerosas placas de ateroma calcificadas parcialmente parietales aórticas, algunas de superficie irregular en el arco y aorta descendente proximal. Dilatación de la aorta ascendente, mide 42 mm. Corazón de tamaño normal, no se observa derrame pericárdico. Linfonodos mediastínicos normales. Fractura por aplastamiento del cuerpo vertebral de T12, con fusión parcial con el cuerpo de T11. No se observa lesiones de carácter infiltrativo.

Impresión diagnóstica:
Sin evidencias de diseminación secundaria. Dilatación aorta ascendente. Ateromatosis aórtica. Fractura vertebral dorsal inferior.